Tomografía computada de tórax
Descripción de hallazgos: Árbol traqueo-bronquial principal permeable. Pulmones hipoinsuflados. Derrame pleural bilateral leve y atelectasias pasivas de los segmentos inferiores adyacentes al derrame, sin cambios significativos al comparar con estudio previo. Hay un tenue vidrio esmerilado que impresiona haber disminuido y que podría estar en contexto de edema. Ascenso del hemidiafragma derecho. Pericardio sin alteraciones. Corazón levemente aumentado de tamaño.. Grandes vasos mediastínicos de trayecto conservado. El tronco de la arteria se encuentra aumentado de calibre, mide 34 mm, la raíz de la Aorta mide 33 mm Linfonodos mediastínicos aumentados levemente de tamaño. Esqueleto torácico sin lesiones. Catéteres venosos yugular izquierdo y yugular derecho con su extremo distal en vena cava superior. Sonda enteral avanzada al abdomen.
Impresión diagnóstica: Leve derrame pleural bilateral y atelectasias basales, sin cambios. Cardiomegalia.